HALLAZGOS:
Árbol traqueo bronquial principal permeable. Grandes vasos mediastínicos sin alteraciones, salvo algunas placas calcificadas en las paredes aórticas. Pequeño nódulo de 3 mm en el lóbulo superior izquierdo, sin cambios con respecto a tomografía previa. Adherencia pleuro-frénica basal anterior derecha. No se observa linfonodos mediastínicos aumentados de tamaño. Cámaras cardíacas de tamaño normal. Calcificaciones en arterias coronarias. No se observa derrame pleural. No se observa derrame pericárdico.

IMPRESIÓN DIAGNÓSTICA:
Pequeño nódulo pulmonar de naturaleza indeterminada, estable en tamaño. Ateromatosis cálcica aórtica y coronaria.